Hallazgos: Vía aérea central permeable. Discreto engrosamiento difuso de las paredes bronquiales. No se identifica imágenes de condensación ni nódulos sospechosos. No se reconoce derrame pleural. Corazón de tamaño normal. No se identifica derrame pericárdico. Pequeñas calcificaciones en arterias coronarias. Grandes vasos mediastínicos de calibre y trayecto conservados. Ateromatosis calcificada del arco aórtico. No se observa adenopatías mediastínicas. Esqueleto sin lesiones traumáticas ni infiltrativas. Esteatosis hepática.
Impresión: Ateromatosis aortocoronaria. Esteatosis hepática.